Informe de TC de tórax
Hallazgos: Árbol tráqueo-bronquial principal permeable. Grandes vasos mediastínicos de trayecto y calibre normal. Tronco de arteria pulmonar de calibre normal, mide 27mm. Pulmones bien insuflados, sin imágenes de condensación. Bronquiectasias cilindricas en el segmento superior del lóbulo inferior derecho, asociado o opacidades centrolobulillares compatibles con impactación mucosa de la vía aérea pequeña. Nódulo subpleural, en vidrio esmerilado, de 4mm en el segmento apicoposterior del LSI. Nódulos calcificados bilaterales, benignos. No se observa derrame pleural. No se observa linfonodos mediastínicos aumentados de tamaño. Corazón de tamaño normal. No se observa derrame pericardico. Calcificaciones parietales del botón aortico. Aumento de volumen de glándula tiroides.
Impresión: Nódulo en vidrio esmerilado que se sugiere controlar. Ateromatosis calcica aortica. Bronquiectasias cilindricas en el lóbulo inferior derecho.